Hallazgos: Árbol traqueo bronquial principal permeable, con escasa cantidad de mucus en la tráquea. No se observa condensación. Nódulos de 3 mm y de 5 mm en el LSD (imagenes 62,138), y de 6 mm en el segmento posterior del LID (imagen 169). Algunos nodulillos centrolobulillares en vidrio esmerilado, de predominio en lóbulos superiores asociados a leve engrosamiento de las paredes bronquiales. Opacidades reticulares subpleurales de predominio de segmentos posteriores de ambos lóbulos. Enfisema centrolobilillar y paraseptal de predominio en los lóbulos superiores, inespecíficas. Bula enfisematosa y atelectasias subsegmentarias en base pulmonar izquierda. Pericardio sin alteraciones. Derrame pleural bilateral, mayor a derecha. Pequeña calcificación de 6 mm pleural basal posterior izquierda. Corazón de tamaño aumentado a expensas de aurícula derecha. Aorta y arteria pulmonar de trayecto conservado. Dilatación del tronco de la arteria pulmonar, mide 32 mm. Calcificaciones parietales de las arterias aorta, coronarias e inicio de las supraaórticas. No se observan linfonodos mediastínicos aumentados de tamaño. Esqueleto torácico sin lesiones traumáticas ni infiltrativas evidentes. Signos degenerativos de columna dorsal.
Impresión diagnóstica: Opacidades centrolobulillares en vidrio esmerilado de predominio en lóbulos superiores sugerente de bonquiolitis respiratoria, la que asociada a engrosamiento de la vía aérea se encuentran en contexto de enfermedad asociada al tabaco. Enfisema pulmonar. Nódulos pulmonares de aspecto indeterminado, se sugiere controlar. Derrame pleural bilateral mayor a derecha. Signos de hipertensión pulmonar. Ateromatosis de la aorta, coronarias y arterias supraórticas.